INFORME DE TC DE TÓRAX

HALLAZGOS:
Abundantes imágenes de enfisema centrolobulillar. El nódulo periférico de 4 mm de diámetro del lóbulo superior derecho ha desaparecido. El nódulo de 5 mm periférico en el segmento superior del lóbulo inferior izquierdo no presenta cambios. Los dos pequeños nódulos de atenuación en “vidrio esmerilado” visibles en el lóbulo superior derecho en examen previo han desaparecido , observándose en dicha zona pequeñas imágenes de enfisema centrolobulillar. No se observa focos de condensación. No se observa derrame pleural. Las imágenes de trombo en arteria pulmonar han desaparecido. Cámaras cardíacas de tamaño normal. Relación ventrículo derecho-ventículo izquierdo de 1,1

IMPRESIÓN:
Desaparición de dos de los nódulos pulmonares en control y persistencia de uno, estable en tamaño. Enfisema pulmonar. Desaparición de las imágenes de tromboembolismo pulmonar. Relación ventrículo derecho-ventrículo izquierdo mayor a 1, lo que puede indicar sobrecarga ventricular derecha.